TC de tórax

Descripción de hallazgos:
Tráquea y bronquios principales permeables. No se identifican nódulos pulmonares sospechosas ni focos de condensación. Persisten las opacidades pleuroparenquimatosas biapicales, sin cambios significativos. Superficies pleurales sin engrosamientos ni derrame. Corazón de tamaño de tamaño normal. Pericardio sin alteraciones. Grandes vasos mediastínicos de calibre y trayecto normales. No se identifican adenopatías mediastínicas ni axilares. No se observa lesiones óseas de carácter destructivo o infiltrativas.

Impresión diagnóstica:
Control Ca testicular tratado. Examen sin evidencia de compromiso metastásico en el tórax.